Descripción de hallazgos:
Árbol tráqueo-bronquial principal permeable. Tubo endotraqueal bien situado. Impactación mucosa de bronquio lingular inferior. Pequeñas opacidades en vidrio esmerilado en segmento pulmonar correpondiente. No hay neumotorax. Grandes vasos mediastínicos de trayecto y calibre normales. Aorta toracica de calibre normal, no hay hematoma periaortico. Atelectasia lobar bibasal. Derrame pleural bilateral. No se observa linfonodos mediastínicos aumentados de tamaño. Corazón de tamaño normal. Fractura por estallido del aspecto lateral izquierdo de T2, asociada a espondilolisis y a anterolistesis consecuente, de T1 sobre T2, con presencia de fragmentos óseos en canal vertebral. Pigtail situado en cavidad pleural a nivel de seno costofrenico izquierdo.

Impresión:
Fractura inestable de T2 con anterolisis de T1 sobre T2 . Derrame pleural bilateral. Atelectasia bibasal.